Descripción de hallazgos: Tráquea vía aérea central permeables. Pulmones parcialmente insuflados, han progresado francamente las opacidades en vidrio esmerilado parcheadas bilaterales, con respecto a estudio previo. No se ha agregado lesiones pulmonares cavitadas. Corazón y vasos mediastínicos de calibre conservado, adenopatías paratraqueales, y en la región supra aórtica. La alteración difusa del hueso en el contexto de osteopetrosis no ha cambiado. No hay derrame pleural ni pericárdico.
Impresión: Progresión del patrón de multifocal en vidrio esmerilado en ambos campos pulmonares, que probablemente representa compromiso infeccioso, y es compatible con infección por neumocistis.